TC de tórax

Hallazgos:
Vía aérea principal permeable. No se observa focos de condensación ni nódulos pulmonares sospechosos. Pequeños nódulos pulmonares calcificados en el segmento superior del lóbulo inferior derecho. No se observa derrame pleural. Superficies pleurales lisas. Grandes vasos mediastínicos de calibre y trayecto normales. Corazón de tamaño normal. Algunos linfonodos mediastínicos menores de 10 mm., varios de ellos calcificados en la región paratraqueal inferior derecha. Linfonodos paraesofágicos derechos de hasta 6 mm. Hernia diafragmática posterior izquierda con contenido adiposo.

Impresión diagnóstica:
Examen sin hallazgos significativos.